Tomografía computada de tórax

Descripción de hallazgos:
Árbol tráqueo-bronquial principal permeable. Imagen sugerente de impactación mucosa de un bronquio subsegmentario en el segmento superior del lóbulo inferior derecho. Arteria pulmonar dilatada a nivel de su tronco, con diámetro de 3.3 cm. Masa pulmonar de bordes espiculados en el segmento basal posterior , de aspecto neoplásico, .que en su reconstrucción multi planar mide 4 x 2 x 6.3 cm en sus diámetros antero posterior, transverso y cefalo caudal respectivamente, Dos nódulos de 2 mm en el segmento apico posterior del pulmon izquierdo. Dos nódulo de 3 mm en el segmento anterior del lobulo superior izquierdo. Nódulo de 3 mm en el segmento basal lateral del lobulo inferior derecho. No se observa derrame pleural. No se observa linfonodos mediastínicos aumentados de tamaño. Corazón de tamaño normal. Glandulas suprarrenales sin alteraciones. Lesiones osteoblasticas compatibles con implantes secundarias en cuerpos vertebrales de T1 y T7.

Impresión:
Masa pulmonar de aspecto neoplásico en lobulo inferior derecho. Nódulos pulmonares bilaterales de naturaleza indeterminado. Signos de hipertensión pulmonar.